Informe de TC de tórax

Descripción de hallazgos:
Buena opacificación de la arteria pulmonar y sus ramas. No se observa defectos de llene en el árbol arterial pulmonar sugerente de trombos. Tronco de la arteria pulmonar de 22 mm de diámetro. Cámaras cardíacas de tamaño conservado, con relación VD/VI menor a 1. Restantes vasos del mediastino de calibre normal. Ateromatosis aórtica y coronaria calcificadas. Vía aérea principal permeable. No se observa focos de condensación ni nódulos sospechosos. Superficies pleurales lisas. No se observa derrame pleural. No se identifica adenopatías mediastínicas. Esqueleto torácico sin alteraciones. Esteatosis hepática. Colelitiasis. Nódulo suprarrenal derecho de 31 mm, de naturaleza indeterminada.

Impresión:
Sin evidencias de tromboembolismo pulmonar. Ateromatosis aortocoronaria calcificada. Esteatosis hepática. Colelitiasis. Nódulo suprarrenal derecho de 31 mm, de naturaleza indeterminada.